Tomografía computada de tórax
Hallazgos: Árbol traqueo bronquial principal permeable. Pulmones sin imágenes de condensación. Escasos nódulos pulmonares bilaterales menores de 5mm, inespecíficos. A modo de ejemplo en lóbulo superior derecho (imagen 77), en lóbulo medio (imagen 167), en lóbulo inferior izquierdo (imagen 167) y el de mayor tamaño de 5 mm en el lóbulo inferior derecho (imagen 160). Superficies pleurales y pericardio sin alteraciones. Corazón de tamaño normal. Grandes vasos mediastínicos de calibre conservado. Linfonodos mediastínicos de tamaño normal. No se observan lesiones infiltrativas en esqueleto torácico. Clips quirúrgicos en lecho vesicular.
Impresión diagnóstica: Pequeños nódulos pulmonares inespecíficos. De no mediar antecedentes de riesgo y dado su pequeño tamaño, eventualmente no requieren seguimiento.